INFORME DE TC DE TÓRAX
DESCRIPCIÓN DE HALLAZGOS: Arbol tráqueo bronquial principal permeable. En el parénquima pulmonar se confirma la presencia de múltiples nódulos no calcificados, distribuidos al azar por el parénquima pulmonar, de distintos tamaños. Los nódulos de mayor tamaño corresponden a uno de 7 mm. en el segmento posterior del lóbulo superior izquierdo, uno de 5 mm. en segmento lateral del lóbulo medio, uno de 8 mm. subpleural en este mismo segmento, uno de 7 mm. en segmento basal lateral de lóbulo inferior izquierdo y de 9 mm. en segmento basal posterior de lóbulo inferior derecho. No observo adenopatías mediastínicas. Grandes vasos del mediastino de calibre y trayecto normal. Calcificaciones ateromatosas en el arco aórtico. Corazón de tamaño normal, no hay alteraciones pericárdicas.
IMPRESIÓN DIAGNÓSTICA: Múltiples nódulos pulmonares bilaterales con aspecto de implantes secundarios.